Tomografía computada de tórax

Descripción de hallazgos:
Árbol tráqueo bronquial principal permeable. Engrosamiento de las paredes bronquiales. Alteración pulmonar difusa caracterizada por retículo intralobulillar, vidrio esmerilado, engrosamiento septal y bronquioectasias por tracción, con compromiso tanto central como periférico y predominio en lóbulos inferiores. Respecto a estudio previo no observo variación significativa. Mínimo enfisema pulmonar. Nódulo cisural de 11 mm en campo derecho (imagen 184). Nódulo del segmento superior del lóbulo inferior izquierdo, de 5 mm (imagen 109). Los nódulos descritos no han variado de forma significativa y no se observan nódulos nuevos. Superficies pleurales y pericardio sin alteraciones. No se observa derrame. Corazón de tamaño normal. Dilatación del tronco de la arteria pulmonar mide 33 mm de diámetro. Restantes vasos mediastínicos de trayecto y calibre normal. Ateromatosis aórtica. Linfonodos para traqueales, pre vasculares y sub aórticos de hasta 10 mm. No se observan lesiones óseas destructivas.

Impresión:
Enfermedad pulmonar difusa con elementos de fibrosis, con patrón no consistente con UIP. Dilatación del tronco de la arteria pulmonar. Nódulos pulmonares y adenopatías mediastínicas, que permanecen estables.